TC de tórax

Hallazgos:
Árbol traqueo-bronquial principal permeable. Pulmones adecuadamente insuflados, sin imágenes de condensación ni nódulos. Superficies pleurales y pericardio sin alteraciones. Corazón de tamaño normal. Grandes vasos mediastínicos de trayecto y calibre normales. Catéter doble lumen yugular derecho con extremo distal en aurícula derecha. Adenopatía prevascular y conglomerado de adenopatías hiliares izquierdas, que en su conjunto miden hasta 18 mm en su diámetro menor, algunas de ellas con centro ligeramente hipodenso. Esqueleto torácico sin lesiones de aspecto agresivo.

Impresión diagnóstica:
Adenopatía mediastínica y conglomerado de adenopatías hiliares izquierdas, de naturaleza indeterminada.